Tomografía computada de tórax
Descripción de hallazgos: Examen con adecuada opacificación del tronco de la arteria pulmonar y sus ramas, sin identificarse defectos de llene compatibles con trombos. El tronco de la arteria pulmonar mide 22 mm. Vía aérea principal permeable. Leve enfisema centroacinar y paraseptal. Focos de vidrio esmerilado y pequeños focos de condensación bilaterales, algunos de morfología redondeada, que comprometen todos los lóbulos pulmonares, de distribución predominantemente periférica y mayor compromiso de los lóbulos superior e inferior derechos. Bandas atelectásicas basales bilaterales. Derrame pleural derecho laminar. Aorta y vasos arteriales supraaórticos permeables, de calibre normal. Ateromatosis aórtica. Corazón de tamaño normal. Escaso derrame pericárdico. No se identifican linfonodos mayores de 10 mm. No se aprecian lesiones óseas de carácter agresivo. Fractura antigua del aspecto lateral de la quinta costilla izquierda y fractura por aplastamiento de T12 aspecto osteoporótica.
Impresión diagnóstica: Sin evidencia de tromboembolismo pulmonar. Neumonía multifocal, con patrón altamente sugerente de COVID-19. Leve enfisema pulmonar. Derrame pleural derecho laminar y escaso derrame pericárdico. Ateromatosis aórtica. Fractura por aplastamiento de T12 aspecto osteoporótica.